Informe de TC de tórax

Hallazgos:
Árbol tráqueo bronquial principal permeable. Bronquio traqueal para el lóbulo superior derecho. Bronquiectasias por tracción en forma bilateral. Marcado enfisema centrolobulillar y paraseptal, más evidente en lóbulos superiores. Extensos focos de relleno alveolar difuso, multifocal y bilateral, de similar distribución, sin embargo de mayor densidad. En particular en el LID se observa mayor condensación, con ocupación y niveles líquido-aéreos en bulas y derrame pleural ipsilateral también de mayor cuantía. Corazón de tamaño levemente aumentado. Calcificaciones coronarias. Arteria pulmonar de calibre aumentado, mide 36 mm. Aorta con calcificaciones parietales. No se observa linfonodos mediastínicos de tamaño mayor a 10 mm. Esqueleto torácico sin lesiones líticas ni infiltrativas.

Impresión:
Focos de condensación pulmonar bilaterales mayor que en el estudio anterior. Derrame pleural derecho de leve mayor cuantía. Severo enfisema y signos de fibrosis pulmonar, sin cambios respecto a tomografía previa.